Antecedentes: Control nódulos pulmonares. Se dispone tomografía computada previa del 30 de julio de 1018 para comparar.
Hallazgos: Tráquea y bronquios de calibre normal, permeables. Persisten nódulos de hasta 4 mm en segmentos del lóbulo superior derecho, lóbulo medio y lóbulo inferior ipsilateral, que no han variado de tamaño respecto del control previo (Imágenes 123, 153, 161). Nódulo con densidad en vidrio esmerilado y con leve dilatación bronquial de 6 mm en segmento superior del lóbulo inferior derecho (imagen 133), sin variación de tamaño. No se han agregado nuevas lesiones nodulares pulmonares ni áreas de condensación. Banda parenquimatosa cicatricial en lóbulo inferior derecho, sin cambios. No hay evidencias de derrame pleural. Corazón de tamaño normal. Ateromatosis aortocoronaria. No se han agregado adenopatías en mediastino. Hernia hiatal. Glándula tiroides no visualizada. No se han agregado lesiones óseas destructivas. Persisten cambios degenerativos.
Impresión diagnóstica: Nódulos pulmonares derechos estables. No hay variación respecto del control previo.